Informe de TC de tórax

Descripción de hallazgos:
Árbol traqueo-bronquial principal permeable. Pulmones adecuadamente insuflados, sin imágenes de condensación ni nódulos. Se observan pequeñas imágenes quisticas centrolobulillares bilaterales y una pequeña bula en el segmento basal lateral izquierdo, que mide 33 mm. Superficies pleurales y pericardio sin alteraciones. Grandes vasos mediastínicos sin alteraciones. Linfonodos mediastínicos de tamaño normal. Corazón de tamaño normal No se observan lesiones óseas traumáticas ni destructivas en el esqueleto toráxico. Hígado de forma y tamaño normales, presenta disminución difusa de su densidad.

Impresión:
Leve enfisema centrolobulillar bilateral. Esteatosis hepática difusa.